Informe de TC de tórax
Hallazgos: Árbol traqueo bronquial principal permeable. Se observa moderado derrame pleural izquierdo y leve derrame pleural derecho de mayor cuantía con respecto a examen previo, asociado a condensaciones bibasales que impresionan por atelectasia pasiva. Nódulos pulmonares izquierdos, sin cambios significativos con respecto a examen previo. Las adenopatías mediastínicas son de tamaño similar. Corazón de tamaño normal. Se observa dilatación del tronco de la arteria pulmonar, el cual mide 33 mm de calibre, con una relación ventrículo derecho-ventrículo izquierdo menor a 1. Esófago con sonda naso gástrica en su interior.
Impresión diagnóstica: Derrame pleural bilateral de leve mayor cuantía con respecto a examen previo. Discreta dilatacion de la arteria pulmonar, lo que puede traducir hipertension pulmonar. Nódulos pulmonares y adenopatías sin cambios con respecto a examen previo.